TC de tórax

Hallazgos:
Vía aérea central principal permeable. Leve engrosamiento bronquial. No identifico focos de condensación, derrame pleural ni neumotórax. Trazas de enfisema pulmonar. Pequeñas opacidades nodulares pulmonares de hasta 3 mm en segmento apical del lóbulo superior derecho (imagen 35 y 36), en segmento apical del lóbulo superior izquierdo (imagen 55), en lóbulo medio (imagen 149) y en segmento anterolateral del lóbulo inferior izquierdo (imagen 195), inespecíficas. Corazón de tamaño normal. Grandes vasos mediastínicos de calibre y trayecto conservado. No identifico adenopatías mediastínicas. Esqueleto torácico sin lesiones agresivas evidentes. En relación a la pared torácica izquierda, bajo la región axilar, entre los músculos serrato anterior y dorsal ancho se identifica una lesión con densidad adiposa homogénea, de morfología fusiforme (-110 UH) y bordes bien definidos, que mide aproximadamente 88 x 44 mm en su diámetros anteroposterior y transverso con una extensión cefalocaudal de 126mm. En este control que muestra algunas calcificaciones en su espesor. No identifico otras lesiones de la pared torácica.

Impresión diagnóstica:
Lesión de estirpe lipomatosa de la pared torácica izquierda. Dentro de los diagnósticos diferenciales considerar lipoma versus lipoma atípico. Trazas de enfisema pulmonar. Pequeños nódulos pulmonares inespecíficos.